Hallazgos: Arbol tráqueo bronquial principal permeable. Estructuras vasculares mediastínicas sin alteraciones salvo algunas placas calcificadas en las paredes aórticas. Tronco de la arteria pulmonar se observa de calibre normal. Cámaras cardiacas de tamaño normal. No se observa derrame pericárdico. Importante enfisema centrolobulillar y paraseptal comprometiendo fundamentalmente los lóbulos superiores. Hacia las bases pulmonares se observa además densidades reticulares intralobulillares y en vidrio esmerilado mezcladas con las áreas de enfisema y escasas bronquiolectasias por tracción lo que indica desarrollo de fibrosis.
Impresión diagnóstica: Enfisema pulmonar. Signos de enfermedad intersticial con escasos fenómenos de fibrosis en la cortical de ambos lóbulos inferiores, con patrón indeterminado.